Hallazgos:
Árbol tráqueo-bronquial principal permeable, con algunos signos de impactación mucosa distal y engrosamiento bronquial. Bronquiectasias cilíndricas en el lóbulo inferior izquierdo. No se observa imágenes de condensación y nódulos de morfología sospechosa.. Nódulos centrolobulillares difusos, con predominio en el lóbulo medio, língula y lóbulos inferiores, con algunas imágenes con configuración de "árbol en brote". Atelectasia parcial del lóbulo inferior derecho y de los segmentos inferior de la língula y basal anteromedial del lóbulo inferior izquierdo, asociadas a bronquiectasias y nódulos calcificados. Bandas atelectásicas crónicas en el lóbulo superior derecho. Patrón en mosaico, con disminución de calibre de los vasos del parénquima pulmonar, especialmente en los lóbulos inferiores. Superficies pleurales sin alteraciones. No se observa derrame pleural. Mínimo derrame pericárdico. Grandes vasos mediastínicos de trayecto y calibre normal. Algunas placas ateromatosas calcificadas en el arco aórtico. Corazón de tamaño normal. No se observa linfonodos mediastínicos aumentados de tamaño. No se aprecian lesiones óseas traumáticas ni destructivas.

Impresión:
Bronquiectasias bilaterales, signos inflamatorios de la vía aérea pequeña y de bronquiolitis constrictiva. Atelectasia parcial crónica de lóbulos inferiores y língula. Ateromatosis aórtica.